Tomografía computada de tórax
Antecedentes clínicos: Baja de peso en estudio.
Descripción de hallazgos: Tráquea y bronquios permeables. No se observan focos de condensación o nódulos sospechosos. Enfisema pulmonar de predominio centrolobulillar y paraseptal en la regiones superiores con bulas de hasta 22 mm. Superficies pleurales normales. Aorta torácica y arteria pulmonar de calibre conservado. Placas de ateroma en la pared aórtica. Corazón de tamaño normal. Linfonodos hiliares y mediastínicos sin alteraciones. El esófago distendido con gas y líquido, con pared de grosor normal. Estructura ósea sin lesiones destructivas o infiltrativas.
Impresión: Enfisema pulmonar. Aterosclerosis aórtica.